Hallazgos: Tráquea y bronquios principales permeables y de calibre normal. En la periferia del lóbulo superior derecho se observa leves cambios cicatriciales periféricos secundarios a radioterapia. No se observan nódulos ni focos de condensación. Superficies pleurales normales. Grandes vasos de calibre normal. Ateromatosis aórtica. Corazón de tamaño normal. No se observan linfonodos hiliares o mediastínicos aumentados de tamaño. Circulación colateral en la región superior del tórax.
Impresión diagnóstica: Examen sin hallazgos sugerentes de diseminación secundaria intratorácica.